Descripción de hallazgos: Examen técnicamente adecuado, con buena opacificación de la arteria pulmonar y sus ramas. No se observan defectos de llene en el árbol arterial pulmonar compatibles con trombos. Tronco de la arteria pulmonar de 25 mm de diámetro. Cámaras cardiacas de tamaño conservado, con relación VD/VI < 1. Grandes vasos mediastínicos sin alteraciones. Calcificaciones parietales a nivel aórtico. No se observan linfonodos mediastínicos aumentados de tamaño. Superficies pleurales y pericardio sin alteraciones. Árbol traqueo-bronquial principal permeable. Pulmones regularmente insuflados, con artefacto de movimiento, sin imágenes de condensación ni nódulos. Fractura del arco posterior de la octava costilla, en proceso de consolidación.
Impresión: Examen sin evidencias de tromboembolismo pulmonar. Fractura del arco posterior de la octava costilla, en proceso de consolidación. Ateromatosis aórtica.